Informe de TC de tórax
Hallazgos: Vía aérea principal permeable. No se observan focos de condensación. Persiste el marcado engrosamiento nodulare de la superficie pleural parietal y mediastínica, con una lesión masiforme de mayor tamaño que mide 41 x 41 mm ubicado en la pleura parietal en relación al lóbulo superior derecho. Algunos de estos engrosamientos han disminuido levemente de grosor respecto al estudio previo y otros permanecen de tamaño similar. Este engrosamiento no presenta un claro plano de clivaje con la pared torácica, sin sobrepasar el límite de la pared, y se extiende también al tejido graso epipericárdico, contactando el pericardio. Derrame pleural derecho moderado similar cuantía que en estudio previo con cambios secundarios a pleurodesis. Atelectasia parcial del lóbulo inferior derecho. Grandes vasos mediastínicos de trayecto y calibre conservados. Ateromatosis cálcica de vasos supraaórticos. Corazón de tamaño normal, no se observa derrame pericárdico. No se identifican adenopatías mediastínicas. Nódulos tiroideos sin cambios. Reservorio de quimioterapia en hemitórax derecho con de venoso con su extremo distal en la unión cavo atrial. Rasgos de fractura del arco anterior de la 2a, 3a y 4ta costilla derecha y de la 2a, 3a y 4ta costilla izquierda. y otro rasgo en el tercio superior del cuerpo esternal, sin desplazamiento significativo. Sin lesiones óseas de aspecto agresivo.
Impresión: Engrosamiento nodular pleural derecho, concordante con antecedente, con mínima disminución de tamaño de algunos de ellos. Diseminación por contigüidad al mediastino anterior sin cambios significativos. Moderado derrame pleural derecho de similar cuantía. Atelectasia parcial del LID. Múltiples fracturas costales y fractura esternal.